Hallazgos: El hematoma intramural de aorta descendente que se controla no muestra cambios significativos en cuanto a su extensión ni espesor. Tampoco hay cambios en los diámetros de la aorta ni en el aneurisma sacular a nivel diafragmático descrito. Las principales arterias infradiafragmáticas y los troncos supraaórticos se identifican permeables. Calcificaciones en los velos de la válvula aórtica y en la pared de la aorta. Como variante anatómica de la arteria vertebral izquierda nace del arco aórtico y el tronco arterial braquiocefálico con la AC común izquierda tienen origen común. Pequeño pseudoaneurisma de rama intercostal derecha, de 5 mm, a la altura de la vena pulmonar inferior derecha, justo detrás del aneurisma de aorta descendente torácica. Tronco de la arteria pulmonar de 31 mm de diámetro. Corazón de tamaño normal. Ateromatosis coronaria. Linfonodos mediastínicos de tamaño normal. Derrame pleural bilateral leve mayor a izquierda, sin cambios significativos. No ha aparecido derrame pericárdico. Árbol traqueo-bronquial principal permeable. Discreta dilatación bronquial cilíndrica bibasal. Atelectasias bibasales, mayores a izquierda, sin cambios significativos. No se observan nódulos sospechosos. Foco de esclerosis en el cuerpo de la escápula derecha, inespecífico. Espondilosis y osteocondrosis dorsal. Persiste sin cambios la elevación del hemidiafragma derecho. Bocio nodular endotorácico.
Impresión: Estabilidad del hematoma intramural Standford B que se controla, así como del aneurisma sacular de la aorta descendente. Dilatación de la arteria pulmonar. Pequeño pseudoaneurisma de rama intercostal derecha. Resto sin cambios significativos.